HALLAZGOS:
Árbol tráqueo-bronquial principal permeable. Tráquea y bronquios principales de paredes engrosadas e irregulares, destacando una disminución de calibre leve de la tráquea superior, secundaria a un abombamiento de su pared lateral. Bronquiectasias varicosas-quísticas bilaterales, de predominio en ambos lóbulos superiores. Bronquiolectasias por tracción en ambos lóbulos inferiores. Formaciones quísticas en el segmento apicoposterior del LSI, de 28 mm y de 18 mm en el LID. Otra formación quística de 22 en el tejido epipericárdico. Pulmones disminuidos de volumen. Extensas opacidades parenquimatosas de predominio peribroncovasculares y en relación a bronquiectasias varicosas de LS. Focos de relleno alveolar nodular bilateral y áreas de impactación mucosa. Opacidades reticulares bibasales Neumotórax leve bilateral. No se aprecia derrame pleural. Engrosamiento pleural bilateral irregular continuo y que compromete las cisuras. Burbujas áreas en el mediastino medio, epipericárdicos y paratraqueales derechos. Grandes vasos mediastínicos de trayecto normal. Placas de ateroma calcificadas en el arco aórtico, a nivel valvular y en menor medida en las arterias coronarias. Arteria pulmonar prominente, mide 32 mm de diámetro. Arteria pulmonar derecha mide 26 mm. Corazón de tamaño normal. Algunas adenopatías mediastínicas, la mayor de ellas mide 12 mm en el eje corto y se ubica en situación prevascular. Cambios degenerativos de la columna dorsal.

IMPRESIÓN:
Enfermedad de la vía aérea central y periférica, con bronquiectasias varicosas-quísticas en ambos LS. Formaciones quísticas parenquimatosas y signos de enfermedad pulmonar difusa con algunos elementos de fibrosis patrón no UIP. Engrosamiento pleural bilateral, inespecífico. Focos de relleno alveolar bilaterales que pueden tener un origen inflamatorio-infeccioso. Neumotórax bilateral leve y burbujas aéreas mediastínicas. Prominencia de la arteria pulmonar. Adenopatías mediastínicas.